Tomografía computada de tórax
Descripción de hallazgos: Tráquea y bronquios principales permeables, con algunas mucosidades en su lumen. Enfisema centrolobulillar confluente, con predominio en los lóbulos superiores. Enfisema paraseptal sustancial, con bulas subpleurales de hasta 2 cm de diámetro. Engrosamiento parietal bronquial difuso y escasas imágenes de impactación mucosa bronquial. Pequeña banda atelectasica en el lobulo medio. Pericardio sin alteraciones. Corazón de tamaño normal. Escasas calcificaciones en territorio de arterias coronarias. Calcificaciones parietales en la raíz aortica a nivel de la unión sinotubular, arco y porción descendente. Grandes vasos mediastínicos de calibre conservado. No se identifican linfonodos mayores a 10 mm. No se observan lesiones óseas traumáticas ni destructivas.
Impresión diagnóstica: Enfisema pulmonar. Enfermedad de la vía aerea caracterizada por engrosamiento de las paredes bronquiales y tapones mucosos. Ateromatosis aortocoronaria.